TC DE TÓRAX

HALLAZGOS:
Insuflación pulmonar adecuada. No se observa nódulos pulmonares. Árbol traqueo bronquial principal permeable. Estructuras vasculares mediastínicas sin alteraciones. No se observan linfonodos mediastínicos aumentados de tamaño. Cámara cardiaca de tamaño normal.

IMPRESIÓN:
Examen sin evidencias sugerentes de diseminación intratorácica de su enfermedad de base.